TC de tórax
Hallazgos: Árbol traqueo-bronquial principal permeable. Signos de disminución de volumen y material de sutura en LID. Los nódulos pulmonares de los restantes segmentos pulmonares no han variado significativamente de tamaño. Engrosamiento pleural basal izquierdo con calcificaciones, sin cambios con respecto a examen previo. No se observa derrame pleural. Grandes vasos mediastínicos sin alteraciones. Corazón de tamaño normal, pericardio sin alteraciones. Linfonodos mediastínicos de tamaño normal. No se observa adenopatías axilares. Signos de mastectomía izquierda. Esqueleto torácico sin lesiones destructivas.
Impresión: Cambios post quirúrgicos en LID. Resto del examen sin variaciones significativas respecto a estudio previo.